Tomografía computada de tórax
Hallazgos: Árbol tráqueo-bronquial principal permeable. Bronquiectasias cilíndricas en el lóbulo medio y segmento anterior del lóbulo superior derecho. Opacidades en vidrio esmerilado asociadas a patrón reticular fino, de distribución parcheada peribroncovascular y algunas zonas algo más periféricas, con bronquioloectasias por tracción, de discreta mayor magnitud respecto de estudio previo. No se identifica un claro gradiente ápico-basal ni áreas de panalización. Se ha acentuado el patrón de atenuación en mosaico bilateral, determinado por áreas de atrapamiento aéreo bilaterales. Nódulos pulmonares ubicados en el segmento apical del lóbulo superior derecho, de 5 mm (imagen 71), en segmento superior del lóbulo inferior derecho, de 4 mm (imagen 149) y segmento anterior del lóbulo superior derecho de 8 mm (imagen 133), los que no presentan cambios significativos respecto de estudio previo. Nódulos pulmonares derechos menores de 3 mm, también sin cambios significativos. No se observa focos de condensación. Corazón de tamaño normal. No se observa derrame pleural.Pericardio sin alteraciones. El tronco de la arteria pulmonar mide 25 mm de diámetro. El resto de los grandes vasos mediastínicos son de trayecto y calibre normales. Ateromatosis cálcica marginal aórtica. No se observa linfonodos mediastínicos aumentados de tamaño. Linfonodos hiliares derechos calcificados, sin cambios. Esqueleto torácico sin lesiones traumáticas ni destructivas evidentes.
Impresión diagnóstica: Signos de enfermedad intersticial con algunos elementos de fibrosis, con patrón inconsistente con UIP, de leve mayor cuantía respecto de estudio previo. La presencia de signos de atrapamiento aéreo hacen considerar el diagnóstico diferencial de neumonitis por hipersensibilidad. Nódulos pulmonares bilaterales, de naturaleza indeterminada, sin cambios significativos respecto a estudio previo.